Tomografía computada de tórax

Hallazgos:
Se obtiene contraste adecuado de la arteria pulmonar y sus ramas. El tronco de la arteria pulmonar se observa dilatado. En las ramas principales se observa grandes defectos de llene periféricos con caracteres de trombos crónicos. Dilatación de las arterias bronquiales. Patrón de atenuación en mosaico en ambos pulmones. Densidades periféricas de base pleural en ambos campos pulmonares particularmente en el lóbulo inferior derecho. Arbol traqueo bronquial principal permeable. No se observa linfonodos mediastínicos aumentados de tamaño. Aumento de tamaño de las cámaras cardíacas ventrículo izquierdo de 2.3. Derrame pericárdico de leve a moderada cuantía.

Impresión:
Imágenes compatibles con TEP crónico con signos de hipertensión pulmonar y sobrecarga ventrículo derecho.